Antecedentes: CA de colon etapa IV en quimioterapia. Se cuenta con tomografías previas para comparar, la última de enero de 2016.
Descripción de hallazgos: Pequeño oídos nódulos pulmonares sin cambios. No han aparecido otros nódulos ni focos de condensación. Superficies pleurales normales. Corazón y grandes vasos sin cambios. Aterosclerosis aórtica y coronaria. No se observan linfonodos mediastínicos o hiliares aumentados de tamaño Ganglios adyacentes a la superficie diafragmática levemente aumentados de tamaño, sin variaciones. Estructura ósea sin lesiones.
Impresión: Pequeños nódulos pulmonares estables.